Descripción de hallazgos: Árbol tráqueo bronquial principal permeable. Pulmones bien insuflados. No se identifican focos de condensación. Pequeños nódulos calcificados menores a 3 mm en el lóbulo medio y en el lóbulo inferior izquierdo, benignos. No se identifican otras imágenes nodulares. Superficies pleurales y pericardio sin alteraciones. Corazón de tamaño normal. Aorta torácica de trayecto y calibre conservado. Placas de ateroma en la pared aórtica. Aumento de calibre del tronco de la arteria pulmonar, mide 32 mm. No se identifican linfonodos mayores a 10 mm. Esqueleto torácico sin lesiones óseas traumáticas ni destructivas.
Impresión diagnóstica: Examen sin evidencias de diseminación torácica de primario conocido. Aumento de calibre de la arteria pulmonar. Aterosclerosis aórtica.